Hallazgos:
Árbol tráqueo-bronquial principal permeable. Grandes vasos mediastínicos de trayecto y calibre normal. Pulmones bien insuflados, sin imágenes de condensación ni nódulos. No se observa derrame pleural. No se observa linfonodos mediastínicos aumentados de tamaño. Corazón de tamaño normal. Incidentalmente se observa imagen quística de 11 mm en el lóbulo hepático izquierdo.

Impresión:
Examen sin hallazgos patológicos.